TC de tórax

Hallazgos:
Vía aérea principal permeable. No se observa focos de condensación. La opacidad pulmonar del segmento basal lateral del lóbulo inferior izquierdo se mantiene de similares características y tamaño. Los nódulos pulmonares sólidos y opacidades pulmonares bilaterales conocidos permanecen de igual tamaño que en el estudio anterior. Pequeños quistes aéreos de pared fina del lóbulo inferior derecho, sin cambios. Superficies pleurales sin alteraciones. Corazón de tamaño normal. Grandes vasos mediastínicos de calibre y trayecto normales. No se identifican linfonodos mediastinicos mayores a 10 mm de diámetro. Esqueleto torácico sin lesiones de aspecto agresivo. Reservorio de quimioterapia pectoral subcutáneo derecho, con extremo de catéter en vena cava superior.

Impresión diagnóstica:
Estudio sin cambios significativos respecto estudio previo.